TC DE TÓRAX

HALLAZGOS:
Arbol tráqueo bronquial principal permeable. Pulmones bien insuflados sin imágenes de condensación. Las bronquiectasias y zonas de impactación mucosas secundarias descritas en examen previo no muestra alteraciones significativas. Estas se ubican principalmente hacia los segmentos lingular y lóbulo medio. Pequeños nódulos y opacidades nodulares sin cambios respecto a examen anterior, algunos de ellos se ubican en localización cisural mostrando forma poligonal, lo que sugiere corresponde a linfonodos. Los grandes vasos mediastínicos son de trayecto y calibre normales. No se observa derrame pleural. No hay evidencias de linfonodos mediastínicos mayores de 10 mm. Corazón de tamaño normal.

IMPRESIÓN DIAGNÓSTICA:
Pequeños nódulos pulmonares de naturaleza de indeterminada sin cambios respecto a examen anterior. Bronquiectasias asociadas a zonas de impactación mucosa en los segmentos medio y lingular.